Tomografía computada de tórax
Hallazgos: Examen con artefacto de movimiento. Árbol traqueo-bronquial principal permeable. Tapones mucosos hacia los segmentos bronquiales subsegmentarios bibasales. Engrosamiento del intersticio peribronquial y septal bilateral y simétrico, asociado a condensaciones perihiliares y bibasales Focos de condensación hacia los segmentos basales, con algunas burbujas en su interior, Leve derrame pleural bilateral, asociado a algunas atelectasias pasivas Corazón aumentado de tamaño, de configuración global, con relación VD/VI < 1. No se observa derrame pericárdico. Grandes vasos mediastínicos de trayecto y calibre normales. Tronco de arteria pulmonar mide 27 mm. Ateromatosis aórtica parcialmente calcificada. Múltiples adenopatías mediastínicas de hasta 14 mm, principalmente lesión paratraqueales bilaterales, prevasculares e hiliares derechas. Esqueleto torácico sin lesiones.
Impresión diagnóstica: Signos de edema pulmonar y derrame pleural bilateral. Focos de condensación hacia los segmentos basales con algunas burbujas en su interior, que podrían estar en contexto de cuadro inflamatorio - Infeccioso. Múltiples adenopatías mediastínicas. Cardiomegalia Ateromatosis cálcica